TC de tórax

Descripción de hallazgos:
Adecuado contraste de arteria pulmonar y ramas segmentarias. Defectos de llene en ramas arteriales subsegmentarias apicales del lóbulo superior derecho, lingular inferior y basal posterior del lóbulo inferior izquierdo compatibles con trombos. Defecto dudoso en la rama lobar superior derecha. Arteria pulmonar de calibre normal, mide 25 mm en el tronco. Corazón de tamaño normal, sin desviación de septo y con relación VD/VI menor a 1. Aorta de calibre y trayecto normales. Linfonodos mediastínicos de tamaño normal. Linfonodos hiliares bilaterales de hasta 12 mm a izquierda. Árbol tráqueo-bronquial principal permeable. Focos de condensación periféricos de patrón heterogéneo en el lóbulo inferior izquierdo y língula, asociados a algunas áreas de opacidad en vidrio esmerilado. Atelectasias subsegmentarias en lóbulos inferiores. No se observa derrame pleural ni neumotórax. Imágenes focales hepáticas hipodensas de hasta 7 mm de naturaleza indeterminada.

Impresión diagnóstica:
Tromboembolismo pulmonar multisegmentario bilateral sin signos de sobrecarga ventricular derecha. Focos de condensación periféricos heterogéneos del lóbulo inferior izquierdo y língula que pueden corresponder a infartos pulmonares y/o focos hemorrágicos. Adenopatías hiliares. Lesiones focales hepáticas hipodensas de naturaleza indeterminada.